Descripción de hallazgos: Artefacto de movimiento. Vía aérea principal permeable. Engrosamiento bilateral de las paredes bronquiales. Enfisema pulmonar centrolobulillar y paraseptal de predominio en lóbulos superiores. Focos de condensación periféricos en segmento apicoposterior del lóbulo superior izquierdo. Hacia caudal adquieren forma nodular y retraen la cisura mayor. No se observa derrame pleural ni neumotórax. Engrosamiento pleural bilateral con extensas placas calcificadas y pequeños fenómenos fibróticos corticales adyacentes. El compromiso pleural incluye pleura diafragmática. Aorta torácica permeable, con extensas placas de ateroma parietales calcificadas y pequeña dilatación a nivel del istmo. El tronco de la arteria pulmonar mide 33 mm. Corazón aumentado de tamaño, con crecimiento de cavidades izquierdas. Extensas calcificaciones en arterias coronarias. Linfonodos mediastínicos de tamaño conservado. Dispositivo marcapaso en pared torácica anterior izquierda con electrodos con extremos en aurícula y ventrículo derecho. Pequeña hernia hiatal por deslizamiento.
Impresión: Focos de condensación del lóbulo superior izquierdo cuya naturaleza no es posible precisar. Se sugiere controlar. Extensas placas pleurales calcificadas bilaterales, asociadas a tenue fibrosis cortical pulmonar bilateral, compatibes con enfermedad pleuro-pulmonar relacionada a asbesto. Enfisema pulmonar. Signos de enfermedad la vía aérea. Aumento de calibre de la arteria pulmonar. Cardiomegalia. Extensa ateromatosis cálcica aórtica y de arterias coronarias.